Informe de TC de tórax
Hallazgos: Árbol tráqueo-bronquial principal permeable. Disminuición del volumen pulmonar, especialmente de lóbulos inferiores. Parénquima pulmonar con patrón reticular asociado a escaso vidrio esmerilado, de distribución periférica y predominio basal, asociado a bronquiectasias y bronquiolectasias por tracción, sin panalización, sin cambios significativos en relación a control previo. No se observan nódulos sospechosos. No se observa derrame pleural. Corazón de tamaño normal. Leve derrame pericárdico, menor que en examen previo. Grandes vasos mediastínicos de trayecto normal. El tronco de la arteria pulmonar mide 32 mm. Calcificaciones parietales en el arco aórtico, troncos supraaórticos y arterias coronarias. Linfonodos mediastínicos paraaórticos y paratraqueales inferiores derechos de hasta 9 mm en su diámetro menor. Linfonodos cervicales inferiores, axilares y supraclaviculares de hasta 10 mm. Esqueleto torácico sin lesiones óseas destructivas. Esófago dilatado, principalmente en su tercio distal con contenido alimentario y gas en su interior, posiblemente en contexto de esclerodermia.
Impresión: Enfermedad pulmonar difusa fibrosa sin cambios significativos. Signos de hipertensión pulmonar. Ateromatosis aórtica y coronaria. Leve derrame pericárdico.